Tomografía computada de tórax
Descripción de hallazgos: Tráquea y bronquios principales permeables y de calibre normal. No se observan focos de condensación ni nódulos pulmonares. Grandes vasos de configuración y calibre conservado. Corazón de tamaño normal. No se observa linfonodos hiliares o mediastínicos aumentados de tamaño. El timo es prominente para la edad del paciente, sin cambios al comparar con estudio previo. En el espesor de este se observa una imagen de morfología nodular de 11 mm de diámetro, que tampoco presenta variaciones al comparar con examen anterior. Glándulas suprarrenales normales.
Impresión: Examen sin cambios significativos al comparar con estudio previo.